TC DE TÓRAX

HALLAZGOS:
Árbol traqueo-bronquial principal permeable. Pulmones adecuadamente insuflados, no se observa imágenes de condensación. Nódulo solido de 4 mm en segmento posterior del LSD (imagen 58), nódulo de 3 mm en segmento anterior del LSD (imagen 113), nódulo), nódulo solido de 2 mm en segmento superior del LII (imagen 133), todos sin cambios respecto a examen anterior. Nódulo solido de 5 mm, de márgenes poco definidos en segmento basal posterior del LID (imagen 223), de menor tamaño que en examen previo (media 7 mm). Superficies pleurales y pericardio sin alteraciones. Corazón de tamaño normal. Grandes vasos mediastínicos de trayecto y calibre normales. Arteria subclavia derecha aberrante, con calcificaciones en su origen. Algunas calcificaciones parietales en arco aórtico. No se observan linfonodos mediastínicos aumentados de tamaño. Imagen redondeada hipodensa en cuerpo vertebral de T11, inespecífica, sin cambios respecto a examen previo. Espondilosis dorsal.

IMPRESIÓN DIAGNÓSTICA:
Nódulos pulmonares sin cambios significativos respecto a examen previo.